Informe de TC de tórax

Hallazgos:
Masa mediastínica anterior con cambios significativos respecto a examen previo, se observa actualmente masa de partes blandas que rodea vena cava superior, aorta y arteria coronaria derecha, tronco de la arteria pulmonar, aurícula y ventrículo derecho, sin plano de clivaje con estas estructuras, la que ha disminuido significativamente de tamaño, actualmente mide 92 x 46 x 88 mm en sus diámetros antero-posterior, transverso y longitudinal, también se ha reducido su componente hipodenso central. Corazón de tamaño normal, la masa adyacente a aurícula y ventrículo derechos invade parcialmente pared lateral y tracto de salida del VD, en menor cuantía que en examen previo. Pericardio sin plano de clivaje con la masa mediastínica. lo que sugiere invasión. No se observa derrame pericárdico. Las adenopatías mediastinicas prevasculares, en cadena mamaria derecha, paratraqueales derechas, subaorticas, en ventana aortopulmonar, subcarinales, paraesofágicas, y paracardiaca derecha visualizadas previamente muestran significativa disminución de tamaño, sin sobrepasar los 10 mm en su eje menor actualmente. Raíz de la aorta presenta contacto mayor al 50% con la masa, lo que sugiere invasión, sin embargo de menor cuantia que en estudio previo, a distal presentan calibre y trayecto normales. Moderada ateromatosis parcialmente calcificada a nivel del arco y aorta descendente y de vasos supraaórticos, así como también de arterias coronarias. Arteria coronaria derecha transcurre al interior de la masa , permeable. Vena cava superior con menores signos de invasión, permeable sin estenosis. Vía aérea central permeable. No se observan imágenes de condensación en parénquima pulmonar. Atelectasia pasiva secundaria a moderado derrame pleural derecho, asociado a algunas imágenes en vidrio esmerilado bibasales mayor a derecha. Pequeño nódulo pulmonar de 3 mm en región ápico-posterior del lóbulo superior izquierdo. Nódulo de 4 mm en el lóbulo medio con aspecto de impactación mucosa. Leve enfisema paraseptal y centro-lobulillar con imagen quística de 17 mm basal izquierda. Moderado derrame pleural derecho y laminar izquierdo. Cambios degenerativos de cuerpos vertebrales. En cortes de abdomen se identifica una masa suprarrenal izquierda heterogénea de aproximadamente 5 cm que ha aumentado de tamaño por incremento del componente necrótico respecto a examen previo.

Impresión:
Masa infiltrativa de mediastino anterior compatible con linfoma, con significativa disminución de su tamaño y de su componente necrótico y de las adenopatías mediastinicas. Masa suprarrenal izquierda de aspecto neoplásico, de mayor tamaño que en examen previo, debido a mayor necrosis central. Moderado derrame pleural derecho con pequeña atelectasia pasiva basal ipsilateral. Ateromatosis aortocoronaria y de vasos supraaórticos. Pequeños nódulos pulmonares de naturaleza indeterminada.